TC de tórax

Antecedentes clínicos:
CA gástrico metastásico etapa 4 en quimioterapia.

Hallazgos:
No se identifican nódulos pulmonares. No se observa derrame pleural. Grandes vasos mediastínicos de trayecto y calibre normales. Corazón de tamaño normal. Pericardio fino. La adenopatía paracardíaca izquierda ha reducido su tamaño a 20 x 16 mm (medía 26 x 17 mm). Tráquea bronquio principal permeable.

Impresión diagnóstica:
Control CA gástrico metastásico. Reducción de tamaño de adenopatías paracardíaca izquierda.